TC de tórax
Hallazgos: La tráquea y vía aérea central permeables. Marcada alteración de la arquitectura pulmonar caracterizada por bronquiectasias quísticas, algunas de las cuales no presentan conexión con la vía aérea central, distribuidas principalmente en el campo pulmonar izquierdo, asociada a disminución de la densidad del parénquima y pobreza vascular distal. Extensas opacidades centrolobulillares ramificadas en árbol en brote en ambos campos pulmonares, pero más abundantes en el lóbulo inferior izquierdo. Masa periférica con abundantes calcificaciones, y retracción de la pleura adyacente en el vértice pulmonar izquierdo. Nódulo periférico de alta densidad, parcialmente calcificado en el segmento ántero-medial del lóbulo inferior izquierdo. Aorta torácica de calibre normal. Arteria pulmonar de calibre conservado. Corazón de tamaño normal. No observo derrame pleural ni pericárdico. No se demostró adenopatías mediastínicas.
Impresión diagnóstica: Extensa alteración de la vía aérea, con presencia de bronquiectasias quísticas, masa parcialmente calcificada en el vértice pulmonar izquierdo y varios nódulos pulmonares también parcialmente calcificados, concordantes con enfermedad granulomatosa antigua. Extensas opacidades centrolobulillares en árbol en brote sugerentes de bronquiolitis infecciosa, en el contexto plantean infección activa TBC como primera posibilidad.